Hallazgos:
Árbol traqueo-bronquial principal permeable. Patrón reticular bilateral, pequeños quistes subplurales, bronquiectasias y bronquiolectasias por tracción, de distribución periférica con gradiente ápico-basal. Con respecto a estudio previo no hay cambios significativos. No se observa imágenes de condensación ni derrame pleural. Superficies pleurales y pericardio sin alteraciones. Corazón de tamaño normal. Grandes vasos mediastínicos de trayecto y calibre normales. Ateromatosis leve de arco aórtico y aorta descendente. Linfonodos mediastínicos de tamaño conservado. Cambios degenerativos de columna dorsal. Resto de esqueleto torácico sin lesiones traumáticas ni infiltrativas.

Impresión diagnóstica:
Enfermedad pulmonar difusa fibrosante, el patrón es compatible con diagnostico de referencia de UIP.